Informe de TC de tórax
Descripción de hallazgos: Examen técnicamente adecuado, con buena opacificación de la arteria pulmonar y sus ramas. No se observan defectos de lleno en el árbol arterial pulmonar compatibles con trombos. Tronco de arteria pulmonar de 26 mm de diámetro. Cámaras cardíacas de tamaño conservado, con relación VD/VI menor a 1. Grandes vasos mediastínicos sin alteraciones. Adenopatía paratraqueal alta derecha de 15 mm en el eje menor. Árbol traqueo-bronquial principal permeable. Pequeña banda atelectásica en segmento basal posterior del lóbulo inferior izquierdo. En el segmento lateral del lóbulo medio se observa foco de relleno alveolar cuneiforme, con broncograma aéreo y bordes mal definidos, sugerente de condensación con algunas burbujas de gas en su interior. Banda atelectásica en segmento medial del lóbulo medio. Leve derrame pleural a derecha que impresiona tabicado, con atelectasia casi completa del lóbulo inferior derecho. Se observan dos lóculos de derrame pleural en el lóbulo superior derecho. Esqueleto torácico sin lesiones traumáticas ni destructivas.
Impresión diagnóstica: Examen sin evidencias de tromboembolismo pulmonar. Condensación del lóbulo medio cavitada. Banda atelectásica en el lóbulo medio. Leve derrame pleural derecho tabicado, con atelectasia del lóbulo inferior derecho secundaria. Adenopatía paratraqueal alta derecha, probablemente reactiva.